Hallazgos:
Árbol traqueo-bronquial principal permeable. Traqueomegalia. Han disminuido las imágenes de relleno alveolar en regiones posteriores de los lóbulos inferiores y regiones posteriores de los lóbulos superiores, este compromiso actualmente corresponde a retículo intralobulillar y vidrio esmerilado asociado bronquiolectasias por tracción, parcheado, de predominio peribroncovascular. Algunos focos de relleno alveolar de la língula ahora corresponden a opacidades en vidrio esmerilado y han aparecido opacidades nodulares en vidrio esmerilado (Imagen 157, serie 1) de 14 mm. Leve retículo subpleural periférico bilateral. Enfisema paraseptal bilateral leve sin cambios. No se observa derrame pleural ni pericárdico. Corazón de tamaño normal. Grandes vasos mediastínicos de calibre y trayecto normales. Ateromatosis aortica leve. Adenopatías hiliares derechas y subcarinal de hasta 11 mm, sin cambios significativos. Esqueleto torácico sin lesiones traumáticas ni infiltrativas evidentes.

Impresión diagnóstica:
Evolución de los focos de relleno alveolar basales a fibrosis pulmonar, inconsistente con UIP. Considerar toxicidad por drogas. Aparición de focos de vidrio esmerilado en la língula, inespecíficos, pueden ser de origen inflamatorio. Adenopatías mediastínicas e hiliares derechas. Enfisema pulmonar leve. Ateromatosis aortica.